TC de tórax
Hallazgos: Árbol traqueo bronquial principal permeable. No se observan imágenes de condensación. Tres nódulos de 4 mm en los segmentos basales lateral y posterior del LID (imágenes 108 y 132) y basal antero - medial del LII (imagen 119) y nódulo poligonal de 4 mm en el segmento lateral del LM (imagen 99), con aspecto de linfonodo intrapulmonar. Extenso enfisema centro - lobulillar y paraseptal distribuido principalmente en lóbulos superiores, con algunas bulas apicales. No se observa derrame pleural. Pericardio sin alteraciones. Corazón de tamaño normal. Grandes vasos mediastínicos de calibre y trayecto conservado. Tronco de la arteria pulmonar mide 23 mm. No se observan linfonodos mediastínicos aumentados de tamaño. No se observan lesiones destructivas en el esqueleto torácico.
Impresión diagnóstica: Enfisema pulmonar. Pequeños nódulos pulmonares bilaterales de naturaleza indeterminada.